INFORME DE TC DE TÓRAX
HALLAZGOS: El foco de condensación del lóbulo superior derecho ha aumentado levemente al comparar con estudio anterior y actualmente sobrepasa la cisura mayor para comprometer el segmento superior del LID. Ha aumentado también el compromiso en vidrio esmerilado de este último segmento. El resto de las opacidades pulmonares visibles se mantienen sin variaciones. No se observan linfonodos mediastínicos aumentados de tamaño. Derrame pleural derecho marginal. Grandes vasos de trayecto y calibre normal. Corazón de tamaño normal.